INFORME DE TC DE TÓRAX
DESCRIPCIÓN DE HALLAZGOS: Artefacto de movimiento que limita parcialmente el estudio. Árbol traqueo-bronquial principal permeable. Lateralización de la tráquea superior a derecha secundaria a dilatación y elongación de grandes vasos. Enfisema paraseptal substancial y centrolobulillar leve. Extensas opacidades en vidrio esmerilado bilaterales difusas de distribución peribroncovascular y periférica, mayor en segmentos medio-superiores, asociado a engrosamiento del los septos intralobulillares configurando aspecto en ¨empedrado¨, que comprometen aproximadamente un 60-70% del volumen pulmonar. Se asocia a pequeños focos condensantes periféricos. Derrame pleural laminar derecho. Cardiomegalia de predominio izquierdo. Gruesas calcificaciones del plano valvular aórtico y de arteria coronarias. Leve derrame pericárdico. Dilatación de la aorta ascendente hasta 50 mm aproximadamente en este estudio no gatillado. Tronco de arteria pulmonar de calibre conservado. Elongación de vasos supraaórticos. Ateromatosis cálcica de la pared de la aorta y de vasos supraórticos. Adenopatías mediastínicas paratraqueales, subaórtica y subcarinales de hasta 13 mm. Pequeña hernia hiatal. No se observa lesiones óseas de aspecto agresivo. Cambios degenerativos multisegmentarios de la columna cérvico-dorsal. Cirrosis hepática asociada a severa ascitis, esplenomegalia y cortocircuitos porto-sistémicos. Aumento de tamaño nodular retroareolar del tejido fibroglandular bilateral concordante con ginecomastia.
IMPRESIÓN: Hallazgos pulmonares altamente sugerentes de neumonía por COVID-19. Adenopatías mediastínicas de aspecto reactivo. Moderado enfisema pulmonar. Cardiomegalia de predominio izquierdo. Leve derrame pericárdico y laminar pleural derecho. Degeneración esclerótica valvular aórtica asociada a dilatación de la aorta ascendente. Ateromatosis aortocoronaria y de troncos supraaórticos. Cirrosis hepática asociada a signos de hipertensión portal caracterizados por severa ascitis, esplenomegalia y cortocircuitos porto-sistémicos.